Hallazgos:
En el segmento anterior del lóbulo superior izquierdo adyacente a los clips metálicos de cirugia previa, se observa un nódulo de 5.4 mm. Se revisa examen del 13.10.2009, apreciándose que dicho nódulo ya estaba presente y media 3 mm. El árbol tráqueo bronquial principal se observa permeble. Imágenes lineales en el segmento tecal del lóbulo superior derecho y segmento basal posterior del lóbulo inferior derecho en relación a cirugía previa. Las estructuras vasculares mediastinicas no presentan alteraciones. Cámaras cardiacas de tamaño normal. No observo derrame pericárdico. No observo derrame pleural. Asas de alambre en relación a esternotomía media. Estructuras vasculares mediastínicas sin alteraciones. Resección del lóbulo tiroideo izquierdo.

Impresión:
Pequeño nódulo pulmonar en el lóbulo superior izquierdo que ha aumentado de tamaño en relación a control previo.